DESCRIPCIÓN DE HALLAZGOS: Examen limitado por artefacto de movimiento respiratorio. Vía aérea principal permeable. Focos de condensación y vidrio esmerilado extensos parcheados, peribroncovasculares y periféricos, que han aumentado en los lóbulos superiores y han disminuido discretamente en la base izquierda. Ha aparecido vidrio esmerilado subpleural en el lóbulo medio. No se observa derrame pleural. Grandes vasos mediastínicos de calibre conservado. Catéter central periférico derecho con extremo distal en vena cava superior. Calcificaciones aórticas. Corazón de tamaño normal, no se observa derrame pericárdico. No se identifican linfonodos mayores de 10 mm. Sin lesiones óseas de carácter agresivo. Calcificaciones en las partes blandas perihumerales derechas. Signos de daño hepático crónico con moderada ascitis y leve esplenomegalia. Colecistolitiasis.
IMPRESIÓN DIAGNÓSTICA: Aumento del compromiso pulmonar respecto a examen previo, especialmente en lóbulos superiores. Ateromatosis aórtica.